TC de tórax
Hallazgos: Diámetros de la raíz aórtica: Anillo 25 mm Senos: 37 mm Unión seno tubular: 27 mm. Aorta ascendente tubular: 32 mm. Arco aórtico a izquierda, arco proximal 28 mm, arco distal: Arco distal 23 mm. Aorta descendente torácica de calibre normal, tortuosa, presentando ateroma no complicado con placas parcialmente calcificadas. Arterias coronarias de origen convencional, calcificación severa de arteria DA. Troncos supraaórticos con secuencia de origen convencional, permeables en segmentos visibles. Tráquea y bronquios principales permeables, parénquima pulmonar levemente hiperinsuflados presentan enfisema leve, y bronquiectasias cilíndricas aisladas en lóbulo inferior derecho.
Impresión: No hay evidencia de dilataciones aneurismáticas en la aorta torácica. Ateromatosis no complicada del arco y segmento descendente de la aorta. Ateromatosis cálcica severa de arterias coronarias. Enfisema pulmonar leve.